TOMOGRAFÍA COMPUTADA DE TÓRAX
HALLAZGOS: Árbol traqueo-bronquial principal permeable. No se observa focos de condensación ni han aparecido nódulos pulmonares mayores a 5 mm. Banda atelectásica en segmento apical del LSD. Sin derrame pleural ni engrosamientos pleurales. Aorta de trayecto y calibre normal. Tronco de la arteria pulmonar mide 29 mm. Corazón de tamaño normal. Sin derrame pericárdico. No se observa linfonodos mediastínicos mayores a 10 mm. Sin lesiones óseas de aspecto agresivo.
IMPRESIÓN DIAGNÓSTICA: Sin evidencia de diseminación secundaria.